Descripción de hallazgos: Vía aérea principal permeable. No se observa focos de condensación. Pequeños nódulos pulmonares sólidos de 3 y 5 mm en el segmento basal posterior del lóbulo inferior derecho (imagen 258 y 210), presentes en examen previo y sin cambios. Superficie pleural lisa, sin derrame. Grandes vasos mediastínicos permeables y de calibre normal. Escasas placas de ateroma hipodensas parietales en aorta descendente. No se observa adenopatías. Dos linfonodos de hasta 6 mm paracardíacos derechos, inespecíficos, también sin cambios. Corazón de tamaño normal, sin derrame pericárdico. Reservorio de quimioterapia en hemitórax anterior derecho, con extremo de catéter en vena cava superior. No se observan lesiones óseas infiltrativas.
Impresión: Pequeños nódulos pulmonares basales derechos, de naturaleza indeterminada, estables. Ateromatosis aórtica leve.